Tomografía computada de tórax
Descripción de hallazgos: Adecuado contraste de la arteria pulmonar y sus ramas, no se identifica defectos de llene sugerentes de trombos. Tronco arterial pulmonar de calibre normal, mide 26 mm. Corazón de tamaño normal, con aumento de grosor de las paredes del VI. Leve derrame pericárdico. Aorta torácica de calibre normal, con algunas placas de ateroma. Linfonodos mediastínicos menores de 10 mm. Derrame pleural bilateral moderado, con densidad de agua, con algunos contornos convexos, que sugieren loculación. Vía aérea principal permeable. Atelectasia casi completa de los lóbulos inferiores y la língula, con áreas de menor densidad de aspecto neumónico y cavitaciones en su espesor. Sin lesiones óseas de carácter agresivo. Fracturas por aplastamiento vertebrales dorsales múltiples.
Impresión: Sin evidencia tromboembolismo pulmonar. Focos de condensación cavitados en língula y lóbulos inferiores. Derrame pleural bilateral moderado loculado. Leve derrame pericárdico. Fracturas vertebrales dorsales por insuficiencia.